TC de tórax
Hallazgos: Tráquea y bronquios principales permeables. En el parénquima pulmonar no se observa focos de condensación ni nódulos pulmonares. No se observa derrame pleural. Pericardio sin alteraciones. Corazón de tamaño normal. Grandes vasos mediastínicos permeables de calibre conservado. Linfonodos mediastínicos de tamaño conservado. No se observa lesiones óseas traumáticas ni destructivas.
Impresión: Examen sin evidencias de diseminación torácica.